TC DE TÓRAX
ANTECEDENTES: Derrame pleural control. Neumonía Covid. Se cuenta con Tc de 11/05/2020.
HALLAZGOS: Examen limitado por condición del paciente. En este contexto no identifico defectos de llene en el tronco de la arteria pulmonar ni en sus ramas principales o segmentarias sugerentes de tromboembolismo. Corazón de tamaño conservado. Leve cantidad de líquido pericárdico. El tronco de la arteria pulmonar mide 27 mm, de calibre normal. Vía aérea central principal permeable. Tubo traqueal a 28 mm de la carina Pulmones poco insuflados. Han aumentado en densidad y extensión las opacidades pulmonares bilaterales, predominando actualmente los focos de condensación bilaterales y periféricos, mayores en segmentos posteriores de LLSS y bases pulmonares. Leve aumento del derrame pleural bilateral, de leve - moderada cuantía. Sonda enteral avanzada al abdomen. Resto sin cambios.
IMPRESIÓN: Examen limitado, no identificando signos sugerentes de tromboembolismo pulmonar. Aumento de las opacidades pulmonares bilaterales, predominando actualmente las imágenes de condensación bilaterales, acordes con cuadro conocido de neumonía Covid 19. Leve a moderado derrame pleural.